TOMOGRAFÍA COMPUTADA DE TÓRAX
HALLAZGOS: Tráquea y bronquios principales permeables, de calibre normal. Han aparecido condensaciones con broncograma aéreo y atelectasias en los segmentos basales de ambos lóbulos inferiores y en el segmento posterior del lóbulo superior derecho. Atelectasia subsegmentaria de la língula. Múltiples nódulos en vidrio esmerilado centrolobulillares, distribuidos en el segmento posterior del lóbulo superior derecho y en ambos lóbulos inferiores, algunos confluentes. Nódulo sólido en el segmento lateral del lóbulo medio, de 5 mm, no visible en estudio previo. Leve derrame pleural bilateral, mayor a izquierda. No se observa neumotórax. No se observa linfonodos mediastínicos mayores de 10 mm. Corazón de tamaño normal. Sin derrame pericárdico. Grandes vasos mediastínicos de trayecto y calibre normal. Tronco de la arteria pulmonar de 31 mm de diámetro, similar a estudio previo. No se observan defectos de llene en el árbol arterial pulmonar compatibles con trombos. Drenaje venoso anómalo del lóbulo superior izquierdo. Placas de ateromatosis aórtica mixtas. Vena subclavia derecha de calibre disminuido asociado a múltiples colaterales venosas ipsilateral. Cambios degenerativos de columna dorsal.
IMPRESIÓN: Condensación-atelectasias asociadas a nódulos en vidrio esmerilado centrolobulillares en el segmento posterior del LSD y ambos lóbulos inferiores, similares al estudio de Noviembre del 2019. Hallazgos descritos podrían estar en contexto de hemorragia alveolar, menos probable neumonía multifocal. Nódulo sólido del lóbulo medio no presente en estudios previos, indeterminado. Derrame pleural bilateral leve, mayor a izquierda. Signos de estenosis de la vena subclavia derecha. Resto del estudio sin cambios significativos.